Tomografía computada de tórax

Descripción de hallazgos:
Árbol traqueo-bronquial principal permeable. No se identifica imágenes de condensación. Pequeña opacidad nodular en vidrio esmerilado de 6 mm en el segmento apicoposterior del lóbulo superior izquierdo, indeterminada (imagen 93). Fino retículo subpleural bilateral, algo mayor en las bases, asociado a escasas bronquiolectasias por tracción. No se observa panalización. Superficies pleurales y pericardio sin alteraciones. Corazón de tamaño normal. Grandes vasos mediastínicos de trayecto y calibre normales. No se observa linfonodos mediastínicos aumentados de tamaño. Imagen nodular retráctil de aproximadamente 30 mm en la región axilar izquierda, puede corresponder a cambios postquirúrgicos. Esqueleto torácico sin lesiones.

Impresión:
Signos de enfermedad pulmonar difusa leve, con patrón indeterminado. Pequeña opacidad nodular en vidrio esmerilado superior izquierda, inespecífica. Se sugiere controlar.